Informe de TC de tórax

Descripción de hallazgos:
Pulmones poco insuflados. Árbol traqueobronquial principal permeable. Pequeños focos de ocupación del espacio aéreo y engrosamiento septal liso en ambos lóbulos superiores, de predominio periférico y mayor a izquierda. Leve a moderado derrame pleural derecho asociado a atelectasia casi completa lobar inferior ipsilateral. Mínimo derrame pleural izquierdo, con bandas parenquimatosas basales izquierdas de aspecto atelectásico. Corazón de tamaño conservado. Pericardio fino, sin derrame significativo. Grandes vasos mediastínicos de calibre conservado. Catéter venoso subclavio derecho con extremo distal en aurícula derecha. No se identifican adenopatías en mediastino. Esqueleto torácico sin lesiones agresivas evidentes.

Impresión:
Focos de relleno alveolar bilaterales en ambos lóbulos superiores, de posible origen congestivo. También pueden corresponder a compromiso inflamatorio infeccioso. Signos de congestión pulmonar. Leve a moderado derrame pleural derecho, con atelectasia lobar inferior. Mínimo derrame pleural izquierdo.